TOMOGRAFÍA COMPUTADA DE TÓRAX

HALLAZGOS:
Vía aérea principal permeable. Leve dilatación bronquial en lóbulos inferiores. Masa pulmonar de aspecto neoplásico en segmento apical del lóbulo superior derecho de 46 x 49 x 48 mm, de contornos lobulados, con algunas espiculaciones, que muestra realce heterogéneo y se asocia a bandas parenquimatosas retractiles apicales. Esta lesión determina amputación de algunas ramas de la arteria pulmonar y de bronquios para segmento apical. También se observa una segunda masa pulmonar de similares características localizada entre el segmento superior del lóbulo inferior derecho y el segmento posterior del lóbulo superior izquierdo, que traspasa la cisura menor y contactando ampliamente e infiltrando la pleura parietal. Esta lesión mide 60 x 42 x 52 mm. Algunos pequeños nódulos pulmonares irregulares, vidrio esmerilado y engrosamiento de los septos adyacentes a las lesiones pulmonares. Se identifican algunas pequeñas imágenes nodulares endobronquiales en el segmento apical del lóbulo superior derecho y en un bronquio subsegmentario del segmento superior del lóbulo inferior derecho, sugerentes de compromiso endobronquial. Se asocia a la presencia de grandes conglomerados de adenopatías que comprometen los espacios prevascular, paratraqueales superiores - inferiores e hiliares derechos y subcarinales. A modo de ejemplo, el conglomerado de mayor tamaño se localiza en mediastino medio - anterior y mide 65 x 35 x 83 mm, el cual engloba lo troncos supraaórticos derechos, comprime y desplaza las venas cava superior, vena braquiocefálica izquierda y yugular izquierda, con aparente infiltración del tronco venoso cercano su confluencia. Existe desarrollo de colaterales venosas contiguas. También se observan adenopatías cervicales bajas derechas, con una de mayor tamaño de 22 mm. Nódulo calcificado en segmento apicoposterior del lóbulo superior izquierdo, con bandas retráctiles que se extienden hacia la pleura. Atelectasias subsegmentarias en ambas bases pulmonares. Enfisema paraseptal leve y centrolobulillar en trazas. No se observa derrame pleural. Leve derrame pericárdico. Corazón de tamaño normal. Calcificaciones en vasos coronarios. Aorta torácica de calibre normal, mide hasta 40 mm en aorta ascendente, con múltiples placas parietales hipodensas, algunas calcificadas. Escasas calcificaciones en arteria subclavia izquierda. Esqueleto torácico sin lesiones infiltrativas evidentes. Fracturas del quinto y sexto arco costal posterior y con signos de consolidación en evolución.

IMPRESIÓN DIAGNÓSTICA:
Masas pulmonares derechas de aspecto neoplásico asociadas a múltiples adenopatías mediastínicas y cervicales, que determinan amputación de bronquios y ramas de la arteria pulmonar para los segmentos pulmonares comprometidos. Signos de estenosis y trombosis parcial de las venas braquiocefálica y de la subclavia derecha cercano a su confluencia, con imagen sugerente de infiltración. Nódulo pulmonar calcificado izquierdo de aspecto secuelar. Enfisema pulmonar. Derrame pericárdico leve. Ateromatosis aortocoronaria y de troncos supraaórticos.